Hallazgos:
Vía aérea principal permeable. Imágenes aisladas de enfisema paraseptal y centrolobulillar. No se observan focos de condensación. Dos nódulos calcificados izquierdos, benignos. Nódulo de 3 mm en el lóbulo superior izquierdo (imagen 67), con el aspecto de un linfonodo intrapulmonar, sin cambios. Nódulo de 3 mm en el lóbulo inferior izquierdo (imagen 188), sin cambios. La opacidad nodular en vidrio esmerilado del LSD, ya no es evidente. Los nódulos en vidrio esmerilado del segmento superior del lóbulo inferior izquierdo, miden 7 y 4 mm (imágenes 113 y 126 respectivamente) y no muestran cambios. Tenue vidrio esmerilado periférico bibasal, inespecífico, pudiera ser de origen hipoventilatorio. Superficie pleural y pericárdca sin alteraciones. No se observa derrame pleural ni pericárdico. Corazón de tamaño normal. Vasos mediastínicos de trayecto y calibre conservado. Ateromatosis calcificada aórtica y de troncos supraaórticos. No se observa linfonodos mediastínicos o hiliares aumentados de tamaño. Esqueleto torácico sin lesiones óseas traumáticas ni destructivas.

Impresión diagnóstica:
Nódulos en vidrio esmerilado persistentes en el lóbulo inferior izquierdo. Resolución de la opacidad nodular en vidrio esmerilado del lóbulo superior derecho. Resto del estudio sin cambios.